Hallazgos: Estudio limitado por artefacto de movimiento respiratorio y adquisición en espiración. Tráquea y bronquios principales permeables. Tubo de traqueostomía con extremo distal a 38 mm de la carina. Focos de relleno alveolar bilateral asociado a áreas parcheadas de opacidad en vidrio esmerilado predominantemente en lóbulos superiores. Moderado derrame pleural bilateral mayor a derecha asociado a atelectasisas pasivas de ambos lóbulos inferiores. Superficie del pericardio sin alteraciones. Corazón de tamaño normal. Grandes vasos mediastínicos de calibre conservado. Algunas placas de ateroma calcificadas en la aorta descendente. Catéter de hemodiálisis yugular derecho con extremo distal en aurícula derecha. Adenopatía mediastínica, paratraqueales y subcarinales de hasta 12 mm. En el esqueleto torácico no se observan lesiones traumáticas ni destructivas.
Impresión: Patrón de rellenar alveolar multifocal, plantean como primera posibilidad focos neumónicos. Adenopatías mediastínicas, posiblemente reactivas. Moderado derrame pleural bilateral. Ateromatosis aórtica.